TOMOGRAFÍA COMPUTADA DE TÓRAX

HALLAZGOS:
Tráquea y bronquios principales permeables, sin lesiones endoluminales. Persiste innumerables opacidades pulmonares bilaterales, algunas en vidrio esmerilado y otras sólidas que se distribuyen difusamente en ambos campos pulmonares, con respecto al estudio previo, la mayor parte de estas opacidades permanece estable, sin embargo dos grandes áreas de consolidación en el lóbulo inferior izquierdo han disminuido discretamente de tamaño a modo de ejemplo, una de ellas en el segmento basal lateral de este lóbulo, actualmente mide 51 mm. y en estudio previo medía 58 mm., y otra basal posterior de este mismo lóbulo mide 62 mm. en comparación con 74 mm. del estudio previo. No observo derrame pleural. En el mediastino la aorta y la arteria pulmonar son de calibre normal, no se encontró adenopatías. Corazón de tamaño normal. No hay adenopatías axilares ni supraclaviculares. No observo lesiones óseas.

IMPRESIÓN DIAGNÓSTICA:
Control de neoplasia pulmonar avanzada, que muestra discreta disminución de tamaño de 2 áreas de consolidación (componente sólido) en el lóbulo inferior izquierdo, mientras el resto de las múltiples lesiones pulmonares permanece estable.